Hallazgos:
Tráquea y bronquios fuentes permeables, con tubo endotraqueal con extremo a aproximadamente 4,3 cm de la carina. Persisten los focos de condensación que comprometen la región central del lóbulo medio y gran partes de los lóbulos inferiores, sin variaciones significativas en cuanto a su extensión y densidad respecto a examen previo. Aún persisten algunas densidades centrolobulillares en lóbulos superiores y lóbulo medio. Han disminuido significativamente los signos de edema intersticial pulmonar. Leve derrame pleural bilateral de similar cuantía. Neumotórax laminar izquierdo sin cambios. Los tubos de drenaje pleurales bilaterales no han variado de posición. Estructuras del mediastino sin cambios. Se ha instalado un catéter venoso yugular derecho cuyo extremo se encuentra en vena cava superior. Sonda enteral con su extremo infradiafragmático.

Impresión:
Control de neumonia multifocal sin variaciones significativas respecto a estudio previo. Algunos signos de bronquiolitis bilateral. Disminución de los signos de edema intersticial pulmonar. Neumotórax izquierdo residual y derrame pleural bilateral sin cambios.